Tomografía computada de tórax

Descripción de hallazgos:
Árbol tráqueo-bronquial principal permeable. Grandes vasos mediastínicos de trayecto y calibre normales. Pulmones hipoinsuflados, con focos de condensación bibasales, asociado a derrame pleural bilateral de leve cuantia, mayor a derecha. Múltiples linfonodos mediastínicos aumentados de tamaño, menores de 10mm.de diámetro maximo. Corazón de tamaño normal. Sonda nasogástrica con extremo distal in situ. Tubo endotraqueal con extremo distal a nivel de T3.

Impresión:
Focos de condensación bibasales, asociados a leve derrame pleural bilateral.